TC de tórax
Hallazgos: Árbol traqueo bronquial principal permeable. Parénquima pulmonar sin imágenes de condensación. Pequeño nódulo sólido aparentemente calcificado de 2 mm en el segmento superior del lóbulo inferior derecho. No se observa nódulos sospechosos. Quiste pulmonar de 11 mm en el segmento ápico-posterior del lóbulo superior izquierdo. Bandas atelectásicas subsegmentarias en lóbulo medio y LII. Corazón de tamaño normal. No se observa derrame pericárdico. Grandes vasos mediastínicos de trayecto y calibre normales. Placas de ateroma parcialmente calcificadas parietales de la aorta descendente y ramas coronarias. No se observa derrame pleural. No se observa linfonodos mediastínicos aumentados de tamaño. Esqueleto torácico sin lesiones sustitutivas. Disminución de altura del aspecto anterior de cuerpos vertebrales dorsales medios e inferiores, especialmente T11.
Impresión diagnóstica: Ateromatosis aortocoronaria.